TC DE TÓRAX
HALLAZGOS: Traquea y bronquios principales permeables y de calibre normal. No se observan focos de condensación. Pequeño nódulo de 3 mm. en el segmento anterior del lóbulo inferior derecho. Nódulo de 2 mm. en el segmento anterior del lóbulo superior izquierdo. Granuloma calcificado en el lóbulo superior izquierdo. Linfonodos calcificados en el hilio izquierdo, sin significado patológico actual. Grandes vasos de configuración y calibre normal. Ateromatosis aórtica. Corazón de tamaño normal. No se observa linfonodos mediastínicos aumentados de tamaño. No se visualizan procesos expansivos. No se observan adenopatías axilares o en las regiones cervicales inferiores.
IMPRESIÓN: Pequeños nódulos pulmonares inespecíficos. Ateromatosis aórtica.